Descripción de hallazgos: Tráquea y bronquios principales permeables. Estructuras vasculares mediastínicas de trayecto y calibre normal. Leve ateromatosis cálcica aórtica y en vasos supraaórticos. Cámaras cardíacas de tamaño normal. No se observa linfonodos mediastínicos aumentados de tamaño. Nodulo sólido de 5 mm de diámetro en el segmento apicoposterior del LSI (imagen 51). Se identifica varios nódulos pulmonares subsolidos bilaterales (vidrio esmerilado). Se consignan aquellos mayores de 5 mm : dos de aproximadamente 10 mm de diámetro en el segmento superior del LII (imagen 97 , 138 ), uno de 6 mm en el segmento posterior de LSD (imagen 91).
Impresión diagnóstica: Nódulos pulmonares subsólidos. Se sugiere control en tres meses y si persisten los nódulos de 10 mm de diámetro, considerarlos lesiones sospechosas.